TC de tórax
Hallazgos: Los nódulos pulmonares visualizados en estudio previo permanecen estables y algunos han disminuido de tamaño levemente. En particular uno que se ubica en el segmento basal lateral izquierdo de 4 mm, que actualmente mide 2 mm. El nódulo de mayor tamaño del lóbulo inferior derecho que medía 1.9 cm mide 1.8 cm. sin embargo un nódulo del segmento anterior del lóbulo superior izquierdo que medía 9 mm actualmente mide 10 mm. Hay un nódulo en el segmento anterior del lóbulo superior derecho que no medía más de 2 mm en estudios anteriores y actualmente mide 5 mm. No se observan focos de condensación. Superficies pleurales normales. Corazón y grandes vasos sin cambios. Ateroesclerosis aórtica y coronaria. No se observan adenopatías hiliares o mediastínicos. No se observan adenopatías supraclaviculares o axilares. Linfonodos supraclaviculares izquierdos prominentes, sin cambios.
Impresión: Nódulos pulmonares bilaterales, con comportamiento mixto según lo descrito. Linfonodos supraclaviculares izquierdos sin cambios.